TOMOGRAFÍA COMPUTADA DE TÓRAX

DESCRIPCIÓN DE HALLAZGOS:
Traquea y bronquios permeables, de calibre normal. No se observan focos de condensación ni nódulos mayores de 5 mm. Superficies pleurales normales, sin derrame. Aorta torácica de calibre conservado. Aumento de calibre de la arteria pulmonar, mide 32 mm. Corazón de tamaño normal. Linfonodos hiliares y mediastínicos de tamaño normal. Linfonodos axilares de tamaño normal. Ganglio cervical inferior izquierdo levemente aumentado de tamaño, mide 14 mm en el eje mayor. No se identifican lesiones óseas. Discopatía T11-T12. Bocio difuso.

IMPRESIÓN:
Ganglio cervical inferior izquierdo levemente aumentado de tamaño, inespecífico. Arteria pulmonar aumentada de calibre. Bocio.